TC de tórax

Descripción de hallazgos:
Vía aérea principal permeable. No se observa focos de condensación ni nódulos pulmonares sospechosos. Pequeños nódulos calcificados pulmonares izquierdos, benignos. Engrosamiento septal liso pulmonar bilateral asociado a opacidades en vidrio esmerilado difusas de predominio central. Leve derrame pleural bilateral. Grandes vasos mediastínicos permeables. Aumento de calibre del tronco arterial pulmonar hasta 45 mm. Aorta torácica permeable de calibre normal, con placas de ateroma predominantemente calcificada. Corazón aumentado de tamaño, con crecimiento de las aurículas. Aumento de grosor de las paredes del VI. Calcificaciones en el plano valvular aórtico y extensas calcificaciones en arterias coronarias. Leve derrame pericárdico. Nódulo mediastínico anterior izquierdo, bien delimitado, adyacente al arco aórtico, con densidad de 30 UH, mide 20 mm. No se observa adenopatías axilares ni hiliares. Tiroides heterogénea, con pequeños nódulos bilaterales, algunos calcificados. Sendos nódulos hipodensos adyacentes al aspecto posterior de la glándula tiroides, el mayor a derecha de 13 mm, que impresionan corresponder a glándulas paratiroides aumentadas de tamaño. Secuelas de fracturas en arcos costales posteriores derechos. Leve alteración de la densidad del esqueleto torácico, especialmente de los cuerpos vertebrales, lo que impresiona en contexto de enfermedad renal crónica.

Impresión:
Signos de edema pulmonar. Leve derrame pleural bilateral y leve derrame pericárdico. Cardiomegalia e hipertrofia ventricular izquierda. Ateromatosis aortocoronaria. Nódulo mediastínico anterior de naturaleza indeterminada, puede corresponder a adenopatía o ser de origen tímico.